Hallazgos:
Examen limitado por importante artefacto de movimiento respiratorio. Vía aérea principal permeable. Condensación y atelectasia de los segmentos basales de los lóbulos inferiores, a derecha algo mayores que en tomografía de abdomen y pelvis del 10 de agosto de 2019. Otros pequeños focos de relleno alveolar periféricos en los lóbulos superiores y en el segmento superior del lóbulo inferior derecho. No se identifica nódulos sospechosos. Trazas de enfisema centroacinar. Superficies pleurales y pericárdica sin alteraciones. Corazón de tamaño normal. Pequeña imagen lineal hipodensa subendocárdica anteroapical y tenue adelgazamiento de la pared miocárdica, sugerente de infarto antiguo. Ateromatosis coronaria. Grandes vasos mediastínicos de trayecto y calibre normales. Ateromatosis aórtica y de vasos supraaórticos parcialmente calcificada. No se observan linfonodos mediastínicos aumentados de tamaño. Esófago dilatado con contenido hidroaéreo. Acentuada cifosis dorsal. Acuñamiento anterior y esclerosis de la sexta y octava vértebra dorsal, sugerentes de fracturas por insuficiencia.

Impresión:
Atelectasias bibasales y pequeños focos de condensación bilaterales. Secuela de infarto miocárdico. Ateromatosis coronaria, aórtica y de vasos supraaórticos. Fracturas de la sexta y octava vértebras dorsales.